Informe de TC de tórax

Descripción de hallazgos:
Árbol tráqueo-bronquial principal permeable. Grandes vasos mediastínicos de trayecto y calibre normal. Pulmones bien insuflados, sin imágenes de condensación ni nódulos. No se observa derrame pleural. No se observa neumotórax. No se observa linfonodos mediastínicos aumentados de tamaño. La adenopatía paraaórtica izquierda descrita en TC de enero 2012 ha disminuido de tamaño, actualmente mide 11 x 6 mm (media 19x17 mm) Corazón de tamaño normal.

Impresión diagnóstica:
Examen sin hallazgos patológicos.